Informe de TC de tórax

Hallazgos:
Árbol tráqueo-bronquial principal permeable. Pulmones adecuadamente insuflados, sin focos de condensación. Pequeños nódulos pulmonares sólidos menores de 3 mm en segmento anterior del lóbulo superior derecho (imagen 98), segmento lateral del lóbulo medio (imagen 175) y segmento apicoposterior del lóbulo superior izquierdo (imagen 97). Nódulo sólido peribroncovascular medial en el lóbulo inferior izquierdo de 8 mm (imagen 207) Opacidad subpleural mal definida de 5 mm de diámetro en el segmento basal posterior del lóbulo inferior izquierdo (imagen 274). Tenue vidrio esmerilado en los lóbulos inferiores en las regiones paravertebrales, inespecífico, pudiera ser hipoventilatorio o residual post tratamiento. No se observa derrame pleural ni neumotórax. Superficies pleurales y pericardio sin alteraciones. Corazón de tamaño normal. Grandes vasos mediastínicos de trayecto y calibre normales. Reservorio de quimioterapia pectoral derecho con extremo distal en vena cava superior. No se observa linfonodos mediastínicos aumentados de tamaño. Cambios post quirúrgicos en el aspecto posterior del cuerpo vertebral T11. Muy tenue imagen osteoblástica en el aspecto anterior del cuerpo vertebral T7, inespecífica. No se observa otras lesiones óseas destructivas ni traumáticas.

Impresión diagnóstica:
Nódulos pulmonares bilaterales de naturaleza indeterminada.